TC de tórax
Hallazgos: Árbol traqueo-bronquial principal permeable. Nódulo de 4 mm en el segmento apical del LSD (imagen 66). Nódulo de 4 mm en el segmento lingular inferior (imagen 131). Superficies pleurales y pericardio sin alteraciones. Corazón de tamaño normal. Grandes vasos mediastínicos de calibre normal. Como variante anatómica se identifica vena cava izquierda persistente, desembocando en aurícula derecha a través del seno coronario. No se observan linfonodos mediastínicos aumentados de tamaño. Esqueleto torácico sin lesiones.
Impresión diagnóstica: Pequeños nodulos pulmonares de naturaleza indeterminada. Vena cava izquierda persistente.